TC de tórax
Hallazgos: Tráquea y bronquios principales permeables. Persisten numerosos nódulos pulmonares, cuyo calibre varía entre los 2 y los 4 mm, distribuidas en ambos campos. No han variado en número ni tamaño . No se observa derrame pleural. No se observa adenopatías mediastínicas. Grandes vasos mediastínicos de calibre normal. Corazón de tamaño normal. Ha disminuido el derrame pericárdico. No se observa derrame pleural.
Impresión: Nódulos pulmonares bilaterales, estables.